HALLAZGOS: Árbol traqueobronquial permeable. Pulmones adecuadamente insuflados, sin imágenes de condensación ni nódulos sospechosos. Superficies pleurales y pericardio sin alteraciones. Grandes vasos mediastínicos de calibre conservado. Corazón de tamaño normal. No se observan linfonodos mediastínicas aumentadas de tamaño. Esqueleto torácico sin lesiones óseas destructivas. Espondilosis dorsal. Pequeña costilla cervical derecha, como variante anatómica. Nódulos tiroideos. Nódulos mamarios izquierdos, descritos en exámenes previos
IMPRESIÓN: Nódulos tiroideos.